Descripción de hallazgos: Examen técnicamente adecuado, con buena opacificación de la arteria pulmonar y sus ramas. Pequeño defecto de llene central para el segmento basal posterior del lóbulo inferior derecho, compatible con trombo. Tronco de la arteria pulmonar de 29 mm de diámetro. Cámaras cardiacas de tamaño conservado, con relación VD/VI < 1. Grandes vasos mediastínicos sin alteraciones. No se observan linfonodos mediastínicos aumentados de tamaño. Superficies pleurales y pericardio sin alteraciones. Árbol traqueo-bronquial principal permeable. En ambos campos pulmonares se identifican áreas de vidrio esmerilado difuso, más confluentes y de mayor magnitud en ambas bases, también se evidencian opacidades de relleno alveolar periféricos y algunos focos de condensación de disposición subpleural principalmente en la base izquierda. Numerosas lesiones líticas de aspecto agresivo en el esqueleto torácico y dorsal y lumbar, en contexto de su diagnóstico de referencia. Catéter venoso con extremo distal en vena cava superior.
Impresión: Tromboembolismo pulmonar segmentario del LID, sin sobrecarga ventricular. Los hallazgos pulmonares pueden estar en contexto de enfermedad pulmonar difusa, ¿secundario a quimioterapia?. No se puede descartar compromiso inflamatorio - infeccioso. Correlacionar con antecedentes clínicos. Lesiones líticas de aspecto agresivo en el esqueleto torácico y lumbar, pueden estar en contexto de su enfermedad de base.